Informe de TC de tórax
Descripción de hallazgos: Tráquea y bronquios principales permeables. Pulmones moderadamente hiperinsuflados, presentan enfisema centrolobulillar moderado de predominio en lóbulos superiores. No se demostró nódulos o masas pulmonares. Superficies pleurales, pericardio sin alteraciones. Corazón y vasos del mediastino de calibre y trayecto normal. Adenopatía paratraqueal derecha de 14 mm (imagen 32). Adenopatía paratraqueal derecha de 10 mm (imagen 39). Adenopatía paratraqueal derecha de 16 mm (imagen 47). Ateroma leve, no complicado del arco aórtico y segmento descendente de la aorta torácica. No se demostró lesiones óseas destructivas.
Impresión diagnóstica: Neoplasia diseminada, con implantes nodales en el mediastino. Moderado a severo enfisema pulmonar. Ateroma de la aorta torácica.